Tomografía computada de tórax
Hallazgos: Vía aérea principal permeable, de paredes engrosadas en forma difusa, con algunas secreciones en el bronquio fuente derecho. Enfisema pulmonar paraseptal sustancial y centroacinar moderado. No se observa condensaciones ni nódulos pulmonares de morfología sospechosa. Algunas líneas parenquimatosas gruesas bibasales. Grandes vasos mediastínicos permeables y de calibre conservado. Placas de ateroma parcialmente calcificadas parietales aórticas y en el origen de los troncos supraaórticos, algunas placas de superficie irregular en la aorta descendente. Corazón de tamaño normal. Calcificaciones coronarias. No se observa derrame pericárdico. Secuelas de fracturas costales posteriores derechas. No se observa lesiones óseas infiltrativas. Linfonodos hiliares y mediastínicos normales, algunos calcificados parcialmente. Calcificaciones en la superficie pleural bilateral, con compromiso de la superficie diafragmática a derecha. Gastrostomía, bien posicionada. Aumento de volumen de las partes blandas de la región cervical inferior, de predominio a izquierda, con áreas de densidad líquida. Pequeña hernia hiatal por deslizamiento. Quistes renales bilaterales de aspecto simple y pequeña lesión focal hepática del segmento II de 13 mm, también de aspecto quístico.
Impresión: Enfisema pulmonar. Signos de enfermedad pleural relacionada a asbesto. Ateromatosis aortocoronaria. Hernia hiatal. Aumento de volumen con componente líquido cervical inferior, pudiera estar en contexto de cambios post tratamiento.